INFORME DE TC DE TÓRAX

HALLAZGOS:
Tráquea y bronquios permeables, de calibre conservado. Bronquiectasias quísticas y cilíndricas bilaterales, las mayores en el lóbulo medio y lóbulo superior derecho. No se observa imágenes de condensación ni nódulos sospechosos. Respecto al estudio previo han aumentado levemente las áreas de retículo con respeto subpleural, asociadas a vidrio esmerilado y bronquiolectasias por tracción periféricas de los lóbulos inferiores. No se sin identifica áreas de panal. No se observa derrame pleural ni neumotórax. Corazón de tamaño normal. Calcificación coronaria en DA. Grandes vasos mediastínicos de trayecto y calibre conservado. Pequeñas placas ateromatosas calcificadas en aorta descendente. No se observan adenopatías mediastínicas. Esqueleto torácico sin lesiones infiltrativas. Secuela de fractura del 8vo arco costal izquierdo. Pequeño nódulo de mama derecha de 8 mm de contornos bien delimitados, sin cambios.

IMPRESIÓN DIAGNÓSTICA:
Enfermedad pulmonar difusa con algunos elementos de fibrosis, con patrón sugerente de NSIP-OP, con leve progresión, posiblemente en contexto de enfermedad de base. Bronquiectasias bilaterales. Leve ateromatosis aortocoronaria.